Antecedentes:
Enfermedad renal crónica en peritoneodiálisis

Descripción de hallazgos:
Tráquea y bronquios permeables. No se identifican focos de condensación ni nódulos mayores de 4 mm. Superficies pleurales normales. Aorta torácica y arteria pulmonar de calibre conservado. Corazón con prominencia el VI. Linfonodos hiliares y mediastínicos de tamaño normal. Estructura ósea sin lesiones destructivas o infiltrativas.

Impresión:
Examen sin hallazgos significativos.